Informe de TC de tórax

Hallazgos:
Traquea y bronquios principales permeables y de calibre conservado. Pequeña imagen quística aislada en el lóbulo inferior izquierdo de 11 mm. En el lóbulo superior medio se visualizan varios pequeños granulomas calcificados. Pequeño nódulo no mayor de 3 mm. en el segmento antero medial del lóbulo inferior izquierdo. Grandes vasos de configuración y calibre conservado. Corazón de tamaño normal. No se observan linfonodos hiliares o mediastínicos aumentados de tamaño. Glándula tiroides sin alteración. Glándulas suprarrenales normales. Lesión focal hepática en el lóbulo derecho de 5 cm. de diámetro con aspecto de una colección. Osteopenia. En el esqueleto axial se observan pequeñas lesiones líticas en cuerpos vertebrales, escápulas y ambos húmeros. Fractura costal derecha.

Impresión diagnóstica:
Pequeño nódulo pulmonar izquierdo de aspecto tomográfico indeterminado. Lesiones líticas óseas hacen plantear el diagnóstico de un mieloma múltiple.